Informe de TC de tórax

Descripción de hallazgos:
Estenosis de la traquea en la región del mediastino superior que determina una disminución del calibre del 30% aproximadamente. El área a este nivel es de 1.9 cm2. Al comparar con estudio del año 2013 no se observan cambios. Nódulo calcificado de 11 mm asociado a opacidades lineales, bula y quistes en ápice derecho, de aspecto residual. Nódulo de base pleural de 3 mm en el segmento posterior del LSD y de 6 mm en el segmento basal posterior del LII que pueden corresponder a linfonodos intrapulmonares. Pulmones sin imágenes de condensación. No se observa derrame pleural. Grandes vasos mediastínicos de trayecto y calibre normal. Corazón de tamaño normal. No se observan linfonodos mediastínicos o hiliares aumentados de tamaño. No se observan adenopatías supraclaviculares o axilares. Tiroides de tamaño normal.

Impresión:
Estenosis traqueal superior leve. Nódulos pulmonares de aspecto benigno.